Informe de TC de tórax
Hallazgos: Examen técnicamente adecuado con adecuada opacificación de la arteria pulmonar y sus ramas. No se observan defectos de llene en el tronco principal de la arteria pulmonar ni en ramas segmentarias compatibles con trombos. El tronco de la arteria pulmonar mide 26 mm de diámetro. Cámaras cardíacas de tamaño conservado, con una relación ventrículo derecho - ventrículo izquierdo menor a 1. Grandes vasos mediastínicos sin alteraciones. No se observan linfonodos mediastínicos aumentados de tamaño. Superficies pleurales y pericardio normales. Árbol tráqueo bronquial principal permeable. Presencia de enfisema centro lobulillar y presencia de bula apical derecha. Atelectasias subsegmentarias en lóbulo inferior izquierdo. Esqueleto torácico sin lesiones evidentes.
Impresión diagnóstica: Examen sin evidencias de tromboembolismo pulmonar. Enfisema pulmonar